Tomografía computada de tórax
Hallazgos: Tráquea y bronquios principales permeables. Leve cantidad de contenido en tráquea y moderada en bronquio fuente derecho. Numerosas opacidades nodulares centrolobulillares, focos de relleno alveolar e imágenes de condensación que comprometen principalmente las regiones medias y ambas bases pulmonares, predominando el compromiso del lóbulo inferior derecho. Se asocia la presencia de un extenso hidroneumotórax loculado en el aspecto posterior del hemitórax derecho, de paredes marcadamente engrosadas, con realce pleural, que muestra algunas burbujas de gas en el espesor del contenido líquido y una imagen calcificada de 9 mm en la porción declive. Algunos de los bronquios subsegmentarios basales posteriores del lóbulo inferior derecho contactan la pared, sin embargo no identifico comunicación evidente a la vía aérea. Diminución de volumen del campo pulmonar derecho. Discreto engrosamiento pleural basal izquierdo, adyacente a los focos de condensación. Leve a moderado enfisema pulmonar centroacinar y mínimo paraseptal, mayor en lóbulos superiores. Bandas atelectásicas bilaterales. Grandes vasos mediastínicos de calibre y trayecto conservados. Leve derrame pericárdico. Corazón de tamaño normal. Tenues calcificaciones en vasos coronarios. Adenopatías mediastínicas paratraqueales superiores derechas, paratraqueales inferiores bilaterales, subcarinales e hiliares bilaterales de hasta 12 mm. Esqueleto torácico sin lesiones de aspecto infiltrativo evidentes. Fracturas costales antiguas bilaterales consolidadas. Engrosamiento esofágico difuso, asociado a la presencia de algunas adenopatías periesofágicas de hasta 8 mm.
Impresión: Extenso hidroneumotórax derecho loculado, con gas e imagen calcificada en su espesor, hallazgos que sugieren sobreinfección (empiema). Numerosos opacidades centrolobulillares, focos de relleno alveolar y de condensación multifocales sugerentes de proceso infeccioso secundario a aspiración. Considerar germen atípico. Enfisema pulmonar. Leve derrame pericárdico. Adenopatías mediastínicas e hiliares, de aspecto reactivo. Ateromatosis de vasos coronarios. Engrosamiento esofágico difuso de aspecto inflamatorio.